TC de tórax
Hallazgos: Árbol traqueo-bronquial principal de calibre normal. La traquea intratoráxica presenta un engrosamiento de su pared postero-lateral izquierda que se desplaza parcialmente con la tos, sugerente de secresiones. Bronquios segmentarios de paredes engrosadas con bronquiectasias cilíndricas en lóbulo medio y língula. Parénquima pulmonar presenta atenuación en mosaico con areas de menor perfusion, asociado a opacidades en arbol en brote y vidrio esmerilado centrolobulillares de distribución predominante en las bases. Escasas bulas aisladas. No se observan imágenes de condensación ni nódulos mayores de 4 mm. Superficies pleurales y pericardio sin alteraciones. Corazón de tamaño normal. Grandes vasos mediastínicos de trayecto y calibre normales. Aorta y vasos supraaórticos con calcificaciones parietales. No se observan linfonodos mediastínicos aumentados de tamaño. Esqueleto torácico sin lesiones óseas destructivas. Pequeña hernia posteromedial diafragmática izquierda con contenido adiposo. Hígado con disminución de su atenuación difusa.
Impresión: Alteración difusa de la vía aerea con elementos de hipersecresion y bronquiolitis obliterativa. Esteatosis hepática difusa.